Tomografía computada de tórax
Hallazgos: Tráquea y bronquios principales permeables. Nódulo sólido de 6 mm en el segmento basal posterior del lóbulo inferior derecho. Nodulo solido de 4 mm en el segmento superior del lóbulo inferior derecho. Nodulo solido de 6 mm en el sergmento basal posterior del lóbulo inferior izquierdo. No se observan focos de condensación. Vasos mediastínicos de trayecto y calibre normal, permeables. No se observa derrame pleural ni neumotórax. Corazón de tamaño normal. No hay derrame pericárdico. No se observan adenopatías medistínicas, hilares ni de la pared torácica. Hernia hiatal, con ascenso del fondo gástrico. Estructura ósea sin hallazgos de relevancia que consignar. Neumoperitoneo residual (antecedente de colecistectomía reciente)
Impresión: Nódulos pulmonares bilaterales.